Descripción de hallazgos: El examen demuestra mínimo neumotórax izquierdo, que no determina desplazamiento de las estructuras vasculares del mediastino. En el vértice pulmonar izquierdo, segmento ápico posterior del lóbulo superior, se encuentra bulas subpleurales, la mayor de las cuales mide 8 mm. En el vértice pulmonar derecho también existe varias bulas subpleurales, la de mayor tamaño mide 2 cm, asociada a una cicatriz parenquimatosa retráctil a este nivel. Atelectasias planas en segmentos basales del lóbulo inferior izquierdo, posiblemente hipoventilatorias. Contornos del mediastino de aspecto tomográfico habitual. Mínimo derrame en el espacio pleural izquierdo. Corazón de tamaño normal. Tubo de drenaje pleural izquierdo que ingresa por vía intercostal y tiene su extremo distal a nivel del vértice.
Impresión: Bulas subpleurales en ambos vértices pulmonares, las de mayor tamaño a derecha. Leve Hidroneumotórax residual izquierdo.